TC de tórax
Descripción de hallazgos: En el presente estudio se aprecia masa pulmonar de aspecto neoplásico que compromete predominantemente el segmento lateral del lóbulo medio, se extiende comprometiendo tanto al lóbulo superior así como también al lóbulo inferior. Mide actualmente 7 x 6,2 cm en sus diámetros transverso y anteroposterior respectivamente. Esta masa contacta la pleura parietal asi como también comprometiendo los bronquios con amputación del bronquio para el segmento medial lateral del lóbulo medio y estenosa los bronquios segmentarios del segmento medial del lóbulo medio y de los segmentos basales del lóbulo inferior derecho. Han aparecido múltiples nódulos con distribución al azar, bilaterales, miden desde los 3 mm hasta 15 mm en el segmento basal anterior del lóbulo inferior izquierdo. Se identifica moderado derrame pleural derecho loculado, asociado a engrosamiento y mayor captación de la pleura parietal y visceral. Superficies pleurales a izquierda y pericardio sin alteraciones. Corazón aumentado de tamaño a expensas de cámaras cardíacas izquierdas. Grandes vasos mediastínicos de calibre y trayecto conservado. Ateromatosis parcialmente calcificada del cayado de la aorta. Múltiples adenopatías mediastínicas paratraqueales inferiores a derecha, paraaórticas, subcarinales e hiliares derechas. La mayor de ellas, paratraqueal inferior derecha, mide 15 mm. Esqueleto torácico sin lesiones óseas traumáticas ni destructivas evidentes. Espondilosis dorsal multisegmentaria. Fractura por acuñamiento anterior del cuerpo vertebral de L1, ya presente estudios previos, sin cambios.
Impresión diagnóstica: Progresión de su enfermedad neoplásica con compromiso neoplásico gran parte el pulmón derecho. Leve aumento del derrame pleural derecho. Aparición de nódulos pulmonares bilaterales sospechosos de lesiones secundarias. Aumento de tamaño de adenopatías mediastínicas.